Informe de TC de tórax

Hallazgos:
Vía aérea principal permeable. No se observan imágenes de condensación ni nódulos pulmonares sospechosos. Pericardio sin alteraciones. No se observa derrame pleural. Grandes vasos mediastínicos de calibre y trayecto normales. Escasas placas cálcicas en aorta. Corazón de tamaño normal. No se observan linfonodos mediastínicos mayores de 10 mm. Tejido tímico remanente en mediastino anterior. Esqueleto torácico sin lesiones infiltrativas ni traumáticas evidentes. En cortes visibles del abdomen se identifican numerosos cálculos renales bilaterales, el mayor de hasta 4 mm a derecha.

Impresión diagnóstica:
Examen sin evidencia de diseminación torácica. Leve ateromatosis aórtica. Nefrolitiasis bilateral.